Hallazgos:
Raíz aórtica de morfología tricúspide, con mínima calcificación. En el diámetro a nivel de la porción sinusal en de 33 mm, la aorta ascendente tubular mide 34 mm, mientras el arco 27 y la aorta descendente 26 mm, sin apreciarse dilatación del trayecto torácico de la aorta ascendente. Ateromatosis con placas parcialmente calcificadas, que no provoca estenosis, en el arco y segmento descendente torácico. Troncos supraaórticos con secuencia de origen convencional, sin áreas de estenosis ni otras alteraciones en su trayecto valorable. Arteria pulmonar de calibre normal. Corazón de tamaño conservado. Arterias coronarias de origen convencional, presenta pequeñas calcificaciones, no hay lesiones obstructivas proximales. No hay alteración de la pleura pericardio. Vía aérea central permeable. Parénquima pulmonar poco insuflados con opacidad hipo ventilatorias bilateral de predominio basal, trazas de enfisema.

Impresión:
Aorta torácica de calibre en límites normales. Ateromatosis no complicada del arco y segmento descendente. Ateromatosis coronaria.